DESCRIPCIÓN DE HALLAZGOS:
Tráquea y bronquios de calibre normal, permeables. No se han agregado lesiones nodulares pulmonares ni áreas de condensación. Persiste granuloma calcificado en lóbulo medio. No hay evidencias de derrame pleural. Corazón de tamaño y configuración normales. Arteria pulmonar de calibre conservado. Aorta de calibre y trayecto normales. Tronco vasculares supraaórticos de calibre normales. No se identifican adenopatías.. Pared tórax se encuentra continua. No se identifican lesiones óseas.

IMPRESIÓN:
Control Ca testicular. Examen sin evidencias de diseminación al tórax por su enfermedad de base. No hay variación respecto del control tomográfico previo.